Informe de TC de tórax
Descripción de hallazgos: Vía aérea principal permeable. Bronquiectasias cilíndricas aisladas en segmento basal posterior del lóbulo inferior derecho. No se observan focos de condensación ni nódulos pulmonares sospechosos. No se observa derrame pleural. Grandes vasos del mediastino de calibre conservado. La raíz de la aorta presenta gruesas calcificaciones parietales, especialmente a nivel sinusal, sin embargo no se identifica calcificaciones significativas en la pared anterior de la aorta ascendente. También hay calcificaciones en el arco y aorta descendente, así como en los troncos supraaórticos. Corazón de tamaño normal. Gruesas calcificaciones en plano valvular mitral y en arterias coronarias. No se observa derrame pericárdico. Linfonodos mediastínicos de tamaño normal. Esqueleto torácico sin lesiones destructivas.
Impresión: Ateromatosis aorto-coronaria según lo descrito. Escasas bronquiectasias en lóbulo inferior derecho.